Descripción de hallazgos:
Tráquea y bronquios permeables. Engrosamiento bronquial difuso. Foco de condensación con componente atelectásico que compromete el lóbulo inferior izquierdo prácticamente en su totalidad, con discreto respeto parcial del segmento superior. También se identifica un foco de condensación - atelectasia en el segmento basal posterior del lóbulo inferior derecho. Engrosamiento bronquial y vidrio esmerilado bibasal asociado. Imagen aérea en el espesor del parénquima condensado en el lóbulo inferior derecho que corresponde a un área enfisematosa respetada. Lóbulo medio disminuido de volumen, con atelectasias subsegmentarias, áreas de vidrio esmerilado y leve engrosamiento de los septos. Moderado enfisema centrolobulillar pulmonar con áreas confluentes y de predominio en lóbulos superiores. Leve enfisema paraseptal, con presencia algunas bullas enfisematosas de hasta 17 mm en regiones apicales. Discreto retículo subpleural periférico en ambas bases. Derrame pleural bilateral leve. Pericardio fino. Corazón levemente aumentado de tamaño, mayor en cavidades izquierdas. Calcificación en arterias coronarias. Arteria pulmonar de calibre normal. Ingurgitación de ambas yugulares. Aorta de calibre y trayecto normales, con múltiples placas de ateroma calcificadas en las paredes. Ateromatosis cálcica en origen de troncos vasculares supraaórticos. Adenopatías en ambos hilios pulmonares de hasta 13 mm, así como en mediastino subcarinal. No se identifican lesiones óseas destructivas en esqueleto torácico. Moderados cambios degenerativos de la columna dorsolumbar. Fusión de dos cuerpos vertebrales dorsales, de aspecto congénito. Pequeñas calcificaciones en tejido mamario derecho. Pequeño nódulo hipodenso tiroideo izquierdo de 5 mm.

Impresión:
Foco de condensación - atelectasia en ambos lóbulos inferiores, mayor a izquierda. Adenopatías hiliares bilaterales y en mediastino, posiblemente reactivas. Leve derrame pleural bilateral. Moderado enfisema pulmonar. Cardiomegalia. Ateromatosis aortocoronaria y de vasos supraaórticos.